TC de tórax

Hallazgos:
Se obtuvo buena representación del territorio arterial pulmonar, con inyección de contraste endovenoso. El tronco y las ramas de la arteria pulmonar son permeables sin evidencias de trombosis. Relación de diámetro ventrículo derecho - ventrículo izquierdo menor a uno. Corazón de tamaño normal. Adenopatías mediastínicas paratraqueales subcarinales y adenopatías hiliares bilaterales simétricas. No observo derrame pleural actual. En el parénquima pulmonar no observo atelectasias. Aorta torácica de calibre normal, con engrosamiento parietal en el arco y segmento descendente distal. Troncos supraaórticos permeables.

Impresión diagnóstica:
Sin evidencias de tromboembolismo pulmonar actual. Adenopatías mediastínicas e hiliares bilaterales. Engrosamiento de la pared aórtica de aspecto inflamatorio.